Informe de TC de tórax

Descripción de hallazgos:
Árbol tráqueo-bronquial principal permeable. No se observan imágenes de condensación. Pequeño nódulo de 2 mm en el segmento apical del lóbulo superior derecho, sin cambios, benigno por criterio de estabilidad (imagen 81). Se ha resuelto la opacidad pulmonar en el segmento basal medial del lóbulo inferior derecho, descritos previamente. Tampoco se aprecian las áreas de retículo periférico en ambos lóbulos inferiores y lóbulo medio, presentes en estudio previo. No se observan variaciones en las imágenes de fibrosis focal en el aspecto más medial del segmento basal posterior del lóbulo inferior derecho, asociado a algunas bronquiectasias. Atelectasias subsegmentarias de los segmentos basales anteromedial y posterior del lóbulo inferior izquierdo, sin cambios. No se observa derrame pleural. Superficie pleural y pericardio sin alteraciones. Grandes vasos mediastínicos de trayecto y calibre normal. Algunas placas ateroma calcificadas en el arco aórtico. Corazón de tamaño normal. No se observa linfonodos mediastínicos aumentados de tamaño. Esqueleto torácico sin lesiones traumáticas ni destructivas. Cambios degenerativos en columna dorsal. Bocio multinodular, sin cambios Hernia hiatal por deslizamiento.

Impresión diagnóstica:
Atelectasia subsegmentaria basal izquierda, sin cambios. Ateromatosis aórtica. Hernia hiatal, sin cambios. Bocio multinodular, sin cambios.